Informe de TC de tórax
Hallazgos: El árbol tráqueo bronquial principal se observa permeable. No se identifican signos de contusión pulmonar ni focos de condensación. No observo derrame pericárdico ni derrame pleural. No observo lesiones óseas ttraumaticas ni destructivas. Corazón de tamaño normal. No observo linfonodos mediastínicos aumentados de tamaño.
Impresión diagnóstica: Examen sin hallazgos patologicos.